TC de tórax
Hallazgos: Árbol traqueo-bronquial principal permeable. Persiste leve dilatación de bronquios segmentarios del lóbulo inferior izquierdo. Enfisema paraseptal y centroacinar moderado, sin cambios. Persisten opacidades en vidrio esmerilado pulmonares bilaterales periféricas, de predominio basal posterior, sin cambios significativos. El nódulo en vidrio esmerilado descrito en la língula se encuentra menos definido y de menor densidad, mide 11 mm (imagen 158). Nódulos del LID permacen estables en número y tamaño, el mayor de ellos mide 7 mm (imagen 222), sin cambios. Los nódulos descritos paracisural izquierdo de 4 mm (imagen 143), apicoposterior del LS izquierdo de 4 mm (imagen 79) y el nódulo cavitado en el segmento apical del LSD de 3 mm (imagen 86), se encuentran sin cambios con respecto a estudio previo. Existen otros nódulos pulmonares bilaterales menores a 4 mm sin cambios. No han aparecido nuevos nódulos. Superficie pleural sin alteraciones. Corazón de tamaño normal. No se observa derrame pericárdico. Dilatación leve de aorta descendente proximal, mide 36 mm, sin cambios. Resto de vasos mediastínicos de trayecto y calibre normales. Ateromatosis cálcica parietal de aorta y arterias coronarias. No se observa linfonodos mediastínicos aumentados de tamaño. Esqueleto torácico sin lesiones traumáticas ni destructivas. Persiste lesión focal hepática de aspecto quístico de 40 mm, sin cambios significativos.
Impresión: Nódulo en vidrio esmerilado en língula, de menor definición y densidad que en estudio previo. Enfisema pulmonar moderado asociado a enfermedad intersticial relacionada al tabaco, con características de neumonía intersticial descamativa (DIP). Nódulos pulmonares bilaterales de naturaleza indeterminada, estables. Ateromatosis cálcica aórtica y de arterias coronarias. Dilatación de aorta descendente.